TC de tórax

Descripción de hallazgos:
Vía aérea principal permeable. No se identifica imágenes de condensación ni nódulos sospechosos. Pequeño quiste aéreo de 13 mm en el segmento superior de lóbulo inferior izquierdo. Opacidades reticulares periféricas de predominio en lóbulos inferiores, que se asocian a engrosamiento leve del intersticio interlobulillar, a bronquiolectasias por tracción y opacidades en vidrio esmerilado parcheadas, que dan un patrón de atenuación en mosaico de tipo infiltrativo. No se observa panal. No se observa derrame pleural. Grandes vasos mediastínicos de calibre y trayecto conservados. Ateromatosis calcificada aórtica. Corazón de tamaño aumentado a expensas de la aurícula izquierda. Calcificación en el anillo mitral. Ateromatosis calcificada de vasos coronarios. No se reconoce derrame pericárdico. No se observan adenopatías mediastínicas. Esqueleto sin lesiones infiltrativas. Cambio degenerativos glenohumerales derechos. Tiroides aumentada de tamaño, con nódulos bilaterales de hasta 9 mm.

Impresión:
Sin evidencia de diseminación torácica. Enfermedad pulmonar difusa con elementos de fibrosis, con patrón de probable neumonía intersticial usual (UIP). Ateromatosis calcificada aórtica y de vasos coronarios. Dilatación de la aurícula izquierda.